TC de tórax
Hallazgos: Se obtuvo una representación adecuada del territorio arterial pulmonar, mediante la inyección de medio de contraste endovenoso, fue valorable hasta el nivel sub-segmentario. El tronco de la arteria pulmonar es de calibre normal. Hay adecuada permeabilidad de todas las ramas intra-pulmonares. La relación de diámetro entre ventrículo derecho y ventrículo izquierdo es menor a 1. Árbol traqueo bronquial principal permeable. Bandas parenquimatosas densas periféricas que compromete segmento lateral de lóbulo inferior izquierdo, de aspecto secuelar asociado a engrosamiento pleural focal. No observo foco de condensación. Aorta torácica de calibre normal, permeable. No hay derrame pleural ni pericárdico. Se observa fractura con consolidación ósea madura de sexto, séptimo y novenos arcos costales anteriores derecho. Como variante anatómica se observó una costilla cervical C7 derecha fusionada al primer arco costal.
Impresión: Sin evidencias de trombo-embolismo pulmonar actual. Secuelas pulmonares parenquimatosas probablemente de infartos pulmonares en lóbulo inferior izquierdo. Costilla cervical derecha. Fracturas costales consolidadas a derecha.